Tomografía computada de tórax

Descripción de hallazgos:
Árbol traqueo-bronquial principal permeable. No observo imágenes de condensación ni nódulos mayores de 5 mm. Superficies pleurales y pericardio sin alteraciones. Grandes vasos mediastínicos de trayecto y calibre conservados. El tronco de la arteria pulmonar mide 22 mm. No observo linfonodos mediastínicos aumentados de tamaño. Esqueleto torácico sin lesiones.

Impresión:
Examen sin evidencias de diseminación de primario conocido.